TC de tórax
Descripción de hallazgos: Vía aérea principal permeable. No se observa focos de condensación ni nódulos pulmonares sospechosos. No se observa derrame pleural. Grandes vasos mediastínicos permeables y calibre normal. Corazón de tamaño normal. No se observa derrame pericárdico. No se observa adenopatías. Arterias bronquiales prominentes. Pequeñas varices periesofágicas distales. No se observa lesiones óseas destructivas. Leve acuñamiento de cuerpos vertebrales dorsales 9no y 11mo, de aspecto degenerativo.
Impresión: Varices periesofágicas. Acuñamiento de cuerpos vertebrales dorsales inferiores.